TC de tórax

Descripción de hallazgos:
Examen con adecuada opacificación de la arteria pulmonar y sus ramas. No se observan defectos de llene en el árbol arterial pulmonar compatibles con trombos. Tronco de la arteria pulmonar mide 30 mm de diámetro. Leve dilatación de cámaras izquierdas, con relación VD - VI menor a 1. Calcificación de arterias coronarias. Calcificación del anillo mitral. Grandes vasos mediastínicos de trayecto y calibre normales. Ateromatosis calcificada del arco aórtico y aorta descendente. Calcificación de vasos supraaórticos. No se observa linfonodos mediastínicos aumentados de tamaño. Superficies pleurales en pericardio sin alteraciones. Árbol traqueo-bronquial principal permeable. No se observan focos de condensación ni nódulos sospechosos. Fino retículo periférico bilateral, algo mayor hacia lóbulo superior izquierdo. Esqueleto torácico sin lesiones traumáticas ni destructivas.

Impresión:
Examen sin evidencias de tromboembolismo pulmonar. Cardiomegalia. Calcificación del anillo mitral. Signos de enfermedad pulmonar intersticial leve. Ateromatosis cálcica aortocoronaria y de vasos supraaórticos.